Informe de TC de tórax
Hallazgos: Vía aérea principal permeable. No se observa focos de condensación ni nódulos pulmonares. Grandes vasos mediastínicos permeables. Tronco de la arteria pulmonar mide 30 mm, sin cambios. Superficies pleurales sin alteraciones. Corazón de tamaño normal. Leve derrame pericárdico, de similar cuantía. No se observan adenopatías mediastinicas ni axilares. Tiroides prominente, sin cambios. Esqueleto torácico sin lesiones óseas de aspecto agresivo.
Impresión: Sin evidencia de diseminación torácica. Resto sin cambios significativos.